Informe de TC de tórax
Descripción de hallazgos: Árbol tráqueo-bronquial principal permeable. No se observa focos de condensación. Persiste el pequeño nódulo de 3 mm en segmento basal anterior del lóbulo inferior derecho (imagen 155), sin cambios. No han aparecido nódulos pulmonares sospechosos. No se identifica derrame pleural ni neumotórax. Corazón de tamaño normal. No se observa derrame pericárdico. Grandes vasos mediastínicos de trayecto y calibre normales. No se observan adenopatías hiliares o mediastínicas. Linfonodo retrocrural derecho de 7 mm, sin cambios. No se identifica lesiones óseas traumáticas ni infitrativas.
Impresión diagnóstica: Control de Ca de recto, sin evidencias de diseminación torácica.